Tomografía computada de tórax

Hallazgos:
Tubo traqueal bien posicionado. Tráquea y bronquio izquierdo permeables. Ocupación parcial del bronquio derecho por material espumoso compatible con secreciones. Pulmones poco insuflados, atelectasia pasiva de los segmentos basales de ambos lóbulos inferiores, con bronquios permeables. Focos de consolidación parcheados peribronquiales en el lóbulo superior derecho y en menor medida lóbulo medio, compatible con focos neumónicos. Aorta torácica y arteria pulmonar de calibre normal. Corazón de tamaño conservado. Derrame pleural bilateral de escasa cuantía. Vía venosa yugular bilateral, ambas con extremo distal en vena cava superior. Sonda enteral por esófago torácico con extremo dirigido al abdomen.

Impresión diagnóstica:
Sugerente de bronconeumonía a derecha. Atelectasia pasiva bibasal. Leve derrame pleural.